Informe de TC de tórax

Hallazgos:
Examen técnicamente adecuado, con buena opacificación de la arteria pulmonar y sus ramas. Defecto de llene que ocluye el lumen de la rama principal derecha de la arteria pulmonar con extensión hacia los segmentos para el lóbulo superior, medio e inferior. También se identifican trombos de aspecto agudo para los segmentos de la língula y lóbulos superior e inferior a izquierda. Tronco de la arteria pulmonar de 28 mm de diámetro. Cámaras cardiacas de tamaño conservado, con relación VD/VI < 1. Grandes vasos mediastínicos sin alteraciones. No se observan linfonodos mediastínicos aumentados de tamaño. Superficies pleurales y pericardio sin alteraciones. Árbol traqueo-bronquial principal permeable. Pulmones sin imágenes de condensación ni nódulos sospechosos. Banda atelectásica basal derecha. Esqueleto torácico sin lesiones traumáticas ni infiltrativas..

Impresión:
Tromboembolismo pulmonar agudo, con compromiso de la arteria pulmonar derecha y las ramas segmentarias en forma bilateral, sin signos de sobrecarga ventricular.